TC de tórax

Hallazgos:
No observo evidencias de remanente ni de lesión expansiva en la región del timo. Aorta y arteria pulmonar de calibre normal. Corazón de tamaño normal, no hay alteraciones pericárdicas. Árbol traqueo bronquial principal permeable. No observo nódulos ni signos de enfermedad pulmonar intersticial. No observo derrame pleural. Aorta moderadamente elongada y tortuosa, con algunas placas ateromatosas calcificadas finas parietales.

Impresión:
No se encuentra evidencia de tejido remanente ni proceso expansivo tímico actual.